Tomografía computada de tórax

Hallazgos:
Árbol traqueo-bronquial principal permeable. Con leve engrosamiento difuso. No observo imágenes de condensación ni nódulos mayores de 5 mm. Alteraciones de la arquitectura pulmonar caracterizada por retículo, bronquiectasias, bronquiolectasias por tracción y escasa panalización, compromiso que es heterogéneo y difuso, de predominio periférico, sin gradiente apico-basal. No observo derrame pleural. Pericardio sin alteraciones. Corazón aumentado de tamaño. El tronco de la arteria pulmonar mide 34 mm, resto de grandes vasos mediastínicos de trayecto y calibre normales. Ateromatosis de la raíz, del arco y de la porción descendente de la aorta y de vasos supraaórticos. Adenopatía paratraqueal inferior derecha de 10 mm. Esqueleto torácico sin lesiones. Pequeña hernia hiatal por deslizamiento. La imagen de abdomen superior muestra signos de daño hepático crónico.

Impresión:
Enfermedad pulmonar intersticial difusa fibrosa con patrón de probable UIP. Signos de hipertensión pulmonar. Cardiomegalia. Ateromatosis aórtica y de vasos supraaórticos. Adenopatía paratraqueal derecha, inespecífica. Hernia hiatal por deslizamiento. Signos de daño hepático crónico.